TC de tórax
Descripción de hallazgos: Árbol tráqueo-bronquial principal permeable. Se observa un pequeño traqueocele posterior derecho de 4 mm a nivel del tronco braquiocefálico derecho. Pequeño nódulo calcificado de 2 mm en el segmento basal lateral del lóbulo inferior derecho, benigno. No se observan nódulos pulmonares de aspecto sospechoso. Superficies pleurales finas. Grandes vasos mediastínicos de calibre y trayecto normal. La aorta ascendente mide 31 mm y el tronco de la arteria pulmonar mide 27 mm. Tronco supraaórtico de calibre y trayecto normal. Como variante anatómica se observa el origen de la arteria vertebral izquierda a partir del arco aórtico. Corazón de tamaño normal. Pericardio fino. No se observan linfonodos mediastínicos aumentados de tamaño. Esófago distendido, con contenido hidroaéreo, a nivel de la unión gastroesofágica se observa un engrosamiento parietal, que se origina a partir de la curvatura menor del estómago, de aspecto neoplásico, asociado a adenopatías en el ligamento gastrohepático. No se observan lesiones óseas traumáticas ni destructivas.
Impresión: Engrosamiento parietal de la unión gastroesofágica, de aspecto neoplásico. No se observan signos de diseminación intratorádcica.